Tomografía computada de tórax
Hallazgos: Examen técnicamente adecuado, con una buena opacificación de la arteria pulmonar y sus ramas. Se identifican defectos de llene endoluminales, los cuales distienden el vaso compatibles con trombos agudos en las arterias segmentarias del LSD, LM, LID, Língula, segmento anterior del LSI y segmento superior del LII El tronco de la arteria pulmonar se encuentra en rango límite superior, mide 29 mm. Corazón de tamaño conservado, con una relación VD/VI mayor a 1. Derrame pleural bilateral, con atenuación de líquido, de mayor cuantía a derecha, asociado a atelectasia pasiva parcial del lóbulo inferior derecho. Pericardio sin alteraciones. Árbol traqueo bronquial principal permeable. No se identifican focos de condensación ni nódulos mayores a 4 mm en el presente estudio. Ateromatosis del arco aórtico y de vasos supraaórticos. No se identifican lesiones óseas traumáticas ni destructivas.
Impresión: Tromboembolismo pulmonar agudo lobar, segmentario y subsegmentario bilateral, con signos de sobrecarga de cavidades derechas. Ateromatosis aórtica y de vasos supraaórticos.